TC de tórax
Descripción de hallazgos: Examen técnicamente adecuado, con buena opacificación de la arteria pulmonar y sus ramas. No se observan defectos de llene en el árbol arterial pulmonar que sugieran trombos. Tronco de la arteria pulmonar de 27 mm de diámetro. Cámaras cardiacas de tamaño conservado, con menor tamaño de las aurículas y VD/VI < 1. Tráquea y bronquios fuente permeables. Extenso compromiso neoplásico pulmonar derecho, hiliar, pleural, pericárdico y mediastínico, con estenosis de grandes vasos, principalmente de las ramas izquierda y derecha de la arteria pulmonar, esta última con flujo filiforme en sus ramas segmentarias, las que sin embargo se encuentran permeables. Oclusión de las venas pulmonares derechas. Similar compromiso estenótico de los bronquios principales para el pulmón derecho, y en menor medida para el izquierdo, con oclusión del bronquio lobar inferior derecho. También se evidencia compromiso infiltrativo de aurícula derecha y parcialmente de la vena cava superior, la que se encuentra comprimida y desplazada hacia anterior. Aorta torácica y troncos supraaórticos de calibre normal. Derrame pleural bilateral, de moderada cuantía a derecha y leve a izquierda. Leve enfisema pulmonar de predominio paraseptal hacia los lóbulos superiores. Engrosamiento intersticial axial y periférico bilateral, más evidentes hacia las regiones peri hiliares y ambas bases, de predominio a derecha, hallazgos que puede estar en contexto de edema pulmonar o linfangitis carcinomatosa. Tenues opacidades en vidrio esmerilado bilaterales, posiblemente en el mismo contexto. Algunas imágenes de relleno alveolar en el lóbulo superior derecho y lóbulo medio. Engrosamiento pleuro pulmonar apical bilateral, posiblemente de origen cicatricial. Esqueleto torácico sin lesiones traumáticas ni infiltrativas evidentes. Nódulo con densidad partes blandas en la pared torácica anterior derecha de 23 x 24 mm, adyacente al 7º arco costal anterior derecho. Ascitis.
Impresión: Examen sin evidencias de tromboembolismo pulmonar. Extenso compromiso neoplásico pulmonar y mediastínico con estenosis/oclusiones vasculares y bronquiales según lo descrito. Opacidades en vidrio esmerilado asociadas engrosamiento del intersticio axial y periférico que pueden estar en contexto de congestión pulmonar. Opacidades de relleno alveolar en lóbulo superior derecho y lóbulo medio, posiblemente de origen inflamatorio-infeccioso sobreagregado. Derrame pleural bilateral, de moderada cuantía derecha y leve a izquierda. Ascitis.